TC de tórax

Descripción de hallazgos:
Árbol tráqueo-bronquial principal permeable. Grandes vasos mediastínicos de trayecto y calibre normal. Pulmones bien insuflados, sin imágenes de condensación ni nódulos. Atelectasias subsegmentaria basal izquierda. No se observa derrame pleural. No se observa linfonodos mediastínicos aumentados de tamaño. Corazón de tamaño normal. Varices esofágicas en tercio distal.

Impresión:
Sin evidencias de diseminación de enfermedad de base al tórax. Varices esofágicas.